Informe de TC de tórax
Hallazgos: Ha disminuido el neumotórax libre derecho. El derrame pleural tabicado ipsilateral ha aumentado levemente de cuantía, con las mismas burbujas aéreas en su espesor. Hay mayor expansión del lóbulo superior, persistiendo la atelectasia del lóbulo inferior de ese lado. Ha desaparecido el derrame pleural izquierdo, con reexpansión de los segmentos posteriores del lóbulo inferior, con algunas bandas atelectásicas residuales. No han aparecido focos de condensación. Ascenso gástrico por el mediastino posterior con sonda enteral en su interior, sin cambios. Se mantiene sin cambios el tamaño y dirección de la fístula gastro-cutánea, que se extiende desde el estómago ascendido, en el nivel del arco aórtico, hasta la región cervical izquierda. Está más definida la pared del estómago ascendido, con regresión parcial del aumento de densidad de tejido adiposo circundante en su tercio proximal. No se observa la colección adyacente descrita previamente. Escasas burbujas aéreas en el mediastino medio y posterior, de menor cuantía. Vasos mediastínicos permeables, de calibre y trayecto normales. Linfonodos paratraqueales derechos superiores y en la ventana aorto-pulmonar levemente aumentados de tamaño, sin cambios. Corazón de tamaño normal. Mínima cantidad de líquido pericárdico, sin cambios. Menor enfisema de las partes blandas de la pared torácica, con algunas burbujas axilares izquierdas.
Impresión: Neumotórax derecho de menor cuantía. Leve mayor cuantía del derrame pleural derecho. Fístula gastro-cutánea post quirúrgica a nivel cervical izquierdo, con disminución de los signos inflamatorios mediastínicos. Mínima cantidad de líquido pericárdico, sin cambios.